Tomografía computada de tórax
Hallazgos: Prótesis valvular aórtica. Prótesis de aorta ascendente. Endoprótesis de aorta desde el cayado hasta la altura inmediatamente adyacente al hiato aórtico. No hay evidente fuga proximal y una fuga en el cayado es dudosa. By pass de troncos supraaórticos, el que va a la subclavia derecha y carótidas está permeable. El puente a la subclavia izquierda está ocluido y el flujo se mantiene por el lúmen falso. El lumen falso se observa permeable hasta la región visible en abdomen. Toda la aorta descendente está dilatada, sin embargo hay importante dilatación aneurismática del cayado aórtico con trombosis parcial con un diámetro de hasta 10.8 cm. de diámetro mayor. El lumen falso podría comunicarse con el verdadero en la región proximal del tronco braquiocefálico el cual está disecado. Corazón de tamaño normal. Pericardio sin alteraciones. Linfonodos hiliares y mediastínicos normales. Tráquea y bronquios permeables. Parénquima pulmonar sin focos de condensación ni nódulos mayores de 3 mm.
Impresión: Disección aórtica operada. Persistencia de la permeabilidad del lumen falso por probable conexión a nivel del tronco braquiocefálico. Dilatación aneurismática de la aorta descendente con importante dilatación y trombosis parcial en el cayado aórtico con un diámetro máximo de 10.8 cm.